Tomografía computada de tórax

Hallazgos:
Se compara con tomografía computada previa del 10/08/2015 Tubo endotraqueal insinuado en bronquio fuente derecho. Disminución del foco de condensación en el pulmón izquierdo. Aparición de extenso foco de condensacion en el LSD y aumento de la condensación en el lóbulo inferior de este lado. Imagen sospechosa de cavitación en el foco de condensación del lóbulo superior derecho. Aumento del derrame pleural en ambos lados particularmente derecha, sin signos categoricos de loculación. Pequeña colección líquida en mediastino anterior, con nivel hidroaéreo, a la altura de la aorta ascendente y tronco de la arteria pulmonar.